Hallazgos:
Vía aérea central permeable. Engrosamiento del intersticio peribronquial. No se observa focos de condensación ni nódulos sospechosos. Engrosamiento septal periférico liso, de predominio en lóbulos superiores. Enfisema paraseptal leve y centroacinar confluente. Tenue vidrio esmerilado en aspecto declive del LID. Atelectasia subsegmentaria língular inferior. Derrame pleural moderado a derecha y leve a izquierda, con atelectasia pasiva parcial del LID. Corazón aumentado de tamaño. Marcapasos en región pectoral izquierda con extremo distal del catéter en VD. Calcificaciones coronarias. Pericardio fino. Tronco de la arteria pulmonar mide 33 mm. Resto de los grandes vasos mediastínicos de trayecto y calibre normal. Placas de ateroma cálcicas parietales en aorta y troncos supraaórticos. No se observa adenopatías mediastínicas. Tampoco hay evidencia de lesiones óseas de aspecto agresivo. Cambios degenerativos multisegmentarios de la columna cervicodorsal. Signos de daño hepático crónico con moderada ascitis. Vesícula en porcelana.

Impresión:
Sin evidencia de neumonía. Cardiomegalia y signos de edema pulmonar, asociado a moderado derrame pleural derecho y leve izquierdo. Severo enfisema pulmonar. Dilatación del tronco de la arteria pulmonar, que puede estar en contexto de hipertensión pulmonar. Ateromatosis aortocoronaria y de troncos supraaórticos. Daño hepático crónico con moderada ascitis. Vesícula en porcelana.